INFORME DE TC DE TÓRAX

DESCRIPCIÓN DE HALLAZGOS:
Examen técnicamente adecuado, con buena opacificación de la arteria pulmonar y sus ramas. No se observan defectos de llene en el árbol arterial pulmonar compatibles con trombos. Tronco de la arteria pulmonar de 32 mm de diámetro. Cámaras cardiacas de tamaño conservado, con relación VD/VI < 1. Grandes vasos mediastínicos sin alteraciones. No se observan linfonodos mediastínicos aumentados de tamaño. Superficies pleurales y pericardio sin alteraciones. Árbol traqueo-bronquial principal permeable. Pulmones adecuadamente insuflados, sin imágenes de condensación ni nódulos. imágenes quísticas pulmonares de hasta 8 mm. Ateromatosis cálcica de aorta torácica y arterias coronarias. Cambios degenerativos de columna dorsal.

IMPRESIÓN:
Examen sin evidencias de tromboembolismo pulmonar. Pequeños quistes pulmonares inespecíficos. Ateromatosis calcica de aorta y arterias coronarias.